Informe de TC de tórax

Hallazgos:
Árbol tráqueo-bronquial principal permeable. Grandes vasos mediastínicos de trayecto y calibre normal. Pulmones bien insuflados, sin sombras de condensación ni nódulos. No se observa derrame pleural ni pericárdico. Neumotórax leve en base derecha No se observa linfonodos mediastínicos aumentados de tamaño. Corazón de tamaño normal. No se observa lesión costal.

Impresión diagnóstica:
Neumotórax leve a derecha